Descripción de hallazgos:
Adecuado contraste de arteria pulmonar y ramas principales. No se observa defectos de llene sugerentes de trombos. El tronco de la arteria pulmonar es de calibre normal. Corazón de tamaño normal, con una relación VD-VI menor a uno. Aorta torácica de calibre normal. Linfonodos mediastínicos de tamaño normal. Vía aérea principal permeable. No se observan focos de condensación. No se observa derrame pleural.

Impresión diagnóstica:
Examen sin evidencias de tromboembolismo pulmonar.